TC de tórax

Hallazgos:
Tráquea y bronquios principales permeables. Bandas de aspecto cicatricial en el ápice pulmonar derecho y lóbulo inferior derecho, estas ultimas asociadas a engrosamientos pleurales (posiblemente corresponden a la opacidad visible en radiografía simple). No se identifican condensaciones ni nódulos pulmonares sospechosos. Corazón y pericardio sin alteraciones. Vasos supraaórticos permeables, sin alteraciones. El tronco de la arteria pulmonar mide hasta 20 mm. Se identifican calcificaciones parietales a nivel del cayado de la aorta, aorta descendente y vasos supraaórticos. Linfonodos mediastínicos menores de 10 mm. Linfonodo periesofágico de 5 mm. de diámetro menor. En el aspecto anterior de la segunda costilla derecha se identifica una fractura antigua consolidada. Aumento de atenuación del tejido adiposo de aspecto cicatricial de la axila derecha. Signos de mastectomía radical derecha. Se identifica una pequeña hernia diafragmatica posterior izquierda con contenido adiposo, sin signos de complicación.

Impresión:
Lesiones de aspecto residual cicatricial a nivel del ápice pulmonar derecho y de la base derecha. No se identifican lesiones de aspecto secundario en este estudio.